Tomografía computada de tórax

Hallazgos:
Árbol tráqueo-bronquial principal permeable. Banda cicatricial en el lóbulo superior izquierdo, asociado a dilatación bronquial. Quiste pulmonar en el lóbulo superior izquierdo de 11 mm, sin cambios. Se observan varios nódulos pulmonares menores de 4 mm de diámetro, periféricos y algunos adyacentes a las cisuras pleurales. No presentan cambios con respecto a examen previo. Grandes vasos mediastínicos de trayecto y calibre normal. Placas de ateromas calcificadas en aorta y arterias coronarias. Pulmones bien insuflados, sin imágenes de condensación. No se observa derrame pleural. No se observa linfonodos mediastínicos aumentados de tamaño. Corazón de tamaño normal. Nódulos tiroideos, sin cambios.

Impresión:
Banda cicatricial y bronquiectasia en el lóbulo superior izquierdo. Nódulos pulmonares, sin cambios respecto a examen previo de noviembre del 2011 Arteriosclerosis aortica y de arterias coronarias.